TOMOGRAFÍA COMPUTADA DE TÓRAX
HALLAZGOS: Árbol tráqueo-bronquial principal permeable. Pulmones sin imágenes de condensación ni nódulos sospechosos. Pequeño nódulo de 4 mm en segmento basal anteromedial del lóbulo inferior izquierdo. Imagen quística de 11 mm en segmento apical del lóbulo superior derecho, posiblemente quiste enfisematoso. No se observa derrame pleural. No se observa linfonodos mediastínicos aumentados de tamaño. Linfonodos hiliares bilaterales de hasta 6 mm, inespecíficos. Grandes vasos mediastínicos de trayecto y calibre normal. Placas ateromatosas calcificadas en arco aórtico. Corazón de tamaño normal. No se observan lesiones óseas traumáticas ni destructivas. Acentuados cambios degenerativos en columna dorsolumbar.
IMPRESIÓN DIAGNÓSTICA: Ateromatosis aórtica.